Tomografía computada de tórax
Hallazgos: Volúmenes pulmonares conservados. No se observa imágenes de condensación. Nódulos en los siguientes segmentos: Apical del lóbulo superior derecho: 3 mm. Posterior de LSD: 3 mm Língula inferior: 2 mm. Antero-medial del lóbulo inferior izquierdo: 3 mm. Basal lateral del lóbulo inferior derecho: 2 mm. Arbol traqueobronquial principal permeable. Corazón de tamaño normal, sin derrame pericárdico. Grandes vasos del mediastino de calibre normal. No se observa linfonodos axilares ni mediastínicos mayores de 10 mm. No hay derrame pleural ni neumotórax.
Impresión diagnóstica: Pequeños nódulos pulmonares de naturaleza indeterminada.